Tomografía computada de tórax
Hallazgos: Vía aérea principal permeable. Bronquiectasias cilíndricas en el segmento anterior del lóbulo superior derecho, lóbulo medio y lóbulos inferiores. No se observa foco de condensación. Persiste tenue opacidad en vidrio esmerilado peribroncovascular en el LM, sin cambios. Ya no se observa la opacidad en vidrio esmerilado en el segmento posterior del LSD. Pequeño nódulo sólido de 4 mm en el segmento posterior del LSD, sin cambios (imagen 136). Superficies pleurales y pericardio sin alteraciones. Corazón de tamaño aumentado con leve dilatación del ventrículo derecho. Placas cálcicas en vasos coronarios y en válvula aórtica. Grandes vasos mediastínicos de trayecto y calibre normal. Ateromatosis cálcica de cayado, aorta descendente y origen de arteria subclavia izquierda. Leve disminución de calibre de la vena braquiocefálica izquierda. No se observa linfonodos mediastínicos ni axilares aumentados de tamaño. Esófago - entero anastomosis, ascendida al tórax. Esqueleto torácico sin lesiones traumáticas ni infiltrativas evidentes. Reservorio de quimioterapia en región pectoral derecha, con extremo distal de su catéter en vena cava superior.
Impresión: Pequeño nódulo en LSD, estable. Opacidad en vidrio esmerilado en LM, sin cambios y resolución de la opacidad en vidrio esmerilado del lóbulo superior derecho. Bronquiectasias bilaterales. Dilatación del ventrículo derecho. Ateromatosis aortocoronaria.